TC DE TÓRAX
DESCRIPCIÓN DE HALLAZGOS: Árbol traqueo-bronquial principal permeable. Leve dilatación bronquial en lóbulo medio y lóbulo superior izquierdo. Nódulos pulmonares bilaterales, todos ellos sin aumento de tamaño significativo; el mayor mide 10 mm, de ubicación peribroncovascular en el segmento apicoposterior del lóbulo superior izquierdo (imagen 118). No han aparecido nuevos nódulos. No se observa imágenes de condensación. Superficies pleurales y pericardio sin alteraciones. Grandes vasos mediastínicos de trayecto y calibre normales. No se observa linfonodos mediastínicos aumentados de tamaño. Esqueleto torácico sin lesiones traumáticas ni infiltrativas evidentes. Reservorio subcutáneo pectoral derecho con catéter con extremo distal en vena cava superior.
IMPRESIÓN: Nódulos pulmonares bilaterales compatibles con implantes secundarios, estables en número y tamaño.